Hallazgos: Árbol traqueo-bronquial principal permeable. Pulmones sin imágenes de condensación. Nódulo sólido de 3mm en el segmento superior de la língula (Imagen 147). Bandas atelectásicas en lóbulo medio y língula. Superficies pleurales y pericardio sin alteraciones. Corazón de tamaño normal. Pequeña hernia hiatal por deslizamiento. Leve elevación de la aorta ascendente, mide 40 mm. Restantes vasos mediastínicos de trayecto y calibre normales. No se observa linfonodos mediastínicos aumentados de tamaño. Esqueleto torácico sin lesiones.
Impresión: Pequeño nódulo pulmonar izquierdo, inespecífico. Leve dilatación de aorta ascendente. Pequeña hernia hiatal por deslizamiento.